Informe de TC de tórax
Hallazgos: Examen limitado por artefacto de movimiento, lo que dificulta la evaluación especialmente de las bases pulmonares. En estas condiciones, no se observan defectos de llene sugerentes de trombos. Arteria pulmonar de calibre normal, mide 23 mm en el tronco. Corazón aumentado de tamaño, sin desviación de septo y con relación VD/VI menor a 1. Árbol tráqueo-bronquial principal permeable. Grandes vasos mediastínicos de trayecto y calibre normales, con algunas placas de ateroma calcificadas parietales aórticas. No se observa focos de condensación, derrame pleural ni neumotórax. No se observa linfonodos mediastínicos aumentados de tamaño.
Impresión diagnóstica: Examen negativo para tromboembolismo pulmonar. Cardiomegalia dada por dilatación de cavidades derechas e izquierdas. Ateromatosis cálcica aórtica.